Tomografía computada de tórax

Descripción de hallazgos:
Arbol tráqueo bronquial principal permeable. Alteración difusa pulmonar caracterizada por engrosamiento intersticial con un patrón reticular intralobulillar de distribución periférica predominantemente en lóbulos inferiores, asociado a escasa panalización, algunas bronquiolectasias por tracción y discretos focos de vidrio esmerilado, este último de menor cuantía respecto a estudio previo. Escasas bronquiectasias por tracción en língula. No se observan focos de consolidación evidentes. Escaso enfisema paraseptal en lóbulos superiores. Dos imágenes micronodulares menores de 3 mm calcificadas derechas, benignas. No se observa nódulos sospechosos. Superficies pleurales y pericardio sin alteraciones. Corazón de tamaño normal. Ateromatosis cálcica coronaria. Grandes vasos mediastínicos de trayecto y calibre normales. El tronco de la arteria pulmonar mide 27 mm. Calcificaciones parietales de la aorta torácica y a nivel de la arteria innominada. No se observan linfonodos mediastínicos aumentados de tamaño. Esqueleto torácico sin lesiones evidentes. Pequeña hernia hiatal por deslizamiento.

Impresión diagnóstica:
Control de enfermedad pulmonar difusa fibrosa, con estabilidad del compromiso fibrótico y disminución del vidrio esmerilado previamente descrito. Ateromatosis aortocoronaria y de troncos supraaórticos.